Descripción de hallazgos: Árbol traqueo-bronquial principal permeable. Pulmones sin imágenes de condensación. En el segmento anterior del LSD, se aprecian dos nódulos sólidos de bordes espiculados y que miden 9 y 13 mm en sus diámetros mayores (imágenes 55 y 70). En el segmento basal lateral del LID, se observa nódulo con broncograma aéreo que mide 6 mm (imagen 112). Pequeño nódulo de 3 mm cisural derecho. Superficies pleurales y pericardio sin alteraciones. Corazón de tamaño normal. Grandes vasos mediastínicos de trayecto y calibre normales. Ateromatosis parietal aórtica. En el cuerpo de la escápula derecha, comprometiendo la glenoides, la porción proximal del acromion y la base de la coracoides, se observa una lesión osteolitica, expansiva, con reacción periostica de aspecto agresivo, que mide 81 x 41 x 79 mm y se asocia a compromiso de las partes blandas adyacentes. No se observan adenopatías regionales. Alteración del patrón trabecular del humero proximal a derecha, sugerente de compromiso neoplasico. Lesiones osteoliticas con reacción perióstica en 8vo arco costal posterior derecho, 2do, 3ro, 4to y 6to arcos anteriores izquierdos, con secuelas de fractura y apófisis espinosa de T1. Nódulos tiroideos hipodensos bilaterales, uno con calcificaciones.
Impresión diagnóstica: Lesión osteolítica agresiva escapular derecha. Considerar entre los diagnósticos diferenciales osteosarcoma versus metástasis. Lesiones costales bilaterales y de apófisis espinosa de T1 de aspecto agresivo, compatibles con implantes secundarios. Nódulos pulmonares bilaterales de aspecto neoplasico.